Informe de TC de tórax
Hallazgos: Persisten pequeños nódulos menores a 5mm en segmento anterior del lóbulo superior derecho, segmento superior del lóbulo inferior izquierdo y segmento superior del lóbulo inferior derecho, sin cambios con respecto a examen previo. Engrosamiento septal bilateral sin cambios significativos. Engrosamiento pleural nodular irregular izquierdo sin variaciones significativas. Pequeño foco de relleno alveolar periférico en lóbulo superior izquierdo, de leve mayor tamaño que en examen previo. Nódulos subcutáneos de la pared anterior del tórax y adenopatías axilares izquierdas de menor tamaño. Árbol tráqueo-bronquial principal permeable. Grandes vasos mediastínicos de trayecto y calibre normal. Aorta con calcificaciones parietales. No se observa derrame pleural. No se observa linfonodos mediastínicos aumentados de tamaño. Corazón de tamaño normal. Nódulo tiroideo heterogéneo con calcificaciones, sin cambios.
Impresión: Nódulos pulmonares bilaterales sin cambios con especto a examen previo. Nódulos de la pared torácica y adenopatías axilares de menor tamaño. Compromiso pleural izquierdo y signos de linfangitis sin cambios significativos.